TC DE TÓRAX
DESCRIPCIÓN DE HALLAZGOS: Vía aérea principal permeable. No se observa focos de condensación. El nódulo sólido peribroncovascular del segmento basal anteromedial del lóbulo inferior izquierdo ha disminuido de tamaño, mide 15 x 6 mm y medía 19 x 12 mm. No han aparecido otros nódulos. Engrosamiento pleural asociado a atelectasia basal posterior izquierdo residual, sin cambios. Grandes vasos mediastínicos permeables. Cambios quirúrgicos de reemplazo valvular aórtico - aorta ascendente. El flap de disección aórtica conocido que comienza en el arco aórtico no presenta variaciones en su extensión torácica ni hacia los troncos supraaórticos. Tampoco hay cambios significativos en los diámetros de la aorta torácica, siendo el máximo de 43 mm, aproximadamente la altura de la vena pulmonar superior derecha. El origen de las arterias coronarias está permeable. Tronco de la arteria pulmonar de calibre normal. Corazón de tamaño normal, no se observa derrame pericárdico. No se observa adenopatías. Esqueleto torácico sin lesiones infiltrativas. Alambres de esternotomía continuos. Reservorio de quimioterapia pectoral subcutáneo derecho, con extremo de catéter en vena cava superior.
IMPRESIÓN: Significativa disminución de tamaño del nódulo del lóbulo inferior izquierdo. Resto del examen sin variaciones.